Informe de TC de tórax

Descripción de hallazgos:
Árbol traqueo-bronquial principal permeable. Bronquiectasias cilíndricas en el lóbulo medio y ambos lóbulos inferiores, de predominio en el segmento basal medio, lateral, y posterior del lóbulo inferior derecho. Atelectasias subsegmentarias en lóbulo medio, língula y ambos lóbulos inferiores. No se identifican focos de condensación ni nódulos mayores 6 mm. Superficies pleurales y pericardio sin derrame, adherencia pleural en seno costofrénico derecho. Aumento del tamaño cardíaco. Calcificaciones en la válvula aórtica y coronarias. Grandes vasos mediastínicos de trayecto y calibre normales. Ateromatosis aórtica y de las ramas supra-aórticas. No se observan linfonodos mediastínicos aumentados de tamaño. Esqueleto torácico sin lesiones traumáticas ni infiltrativas evidentes. Bocio nodular de predominio en el lóbulo derecho. Hernia hiatal por deslizamiento, de pequeño tamaño. Vía biliar de calibre aumentado, mide de 12 mm. Cicatriz en el polo superior del riñón izquierdo. Nódulos hipodensos en el riñón izquierdo, indeterminados. Espondilosis multisegmentaria.

Impresión:
Atelectasia subsegmentaria en lóbulo medio, língula y ambos lóbulos inferiores. Bronquiectasias de predominio en lóbulo medio. Cardiomegalia. Calcificaciones en la válvula aórtica. Ateromatosis aortocoronaria. Bocio. Hernia hiatal. Dilatación de la vía biliar, sin un factor obstructivo evidente. Nódulos en el riñón izquierdo, indeterminados. Cicatriz parenquimatosa del riñón izquierdo.